TC DE TÓRAX
HALLAZGOS: Árbol traqueo-bronquial principal permeable. Pulmones sin imágenes de condensación. Nódulo de 3 mm en el segmento posterior del LSD (imagen 38). Nódulo de 3 mm en el segmento anterior del LSD (imagen 53). Nódulo de 4 mm en el segmento anterior del LSI (imagen 47). Superficies pleurales y pericardio sin alteraciones. Corazón de tamaño normal. Aumento de calibre de la aorta ascendente de 40 mm. Ateromatosis aórtica y de arterias coronarias. No se observa linfonodos mediastínicos aumentados de tamaño. Esqueleto torácico sin lesiones traumáticas ni infiltrativas evidentes. Hemangioma en cuerpo vertebral de T7.
IMPRESIÓN DIAGNÓSTICA: Nódulos pulmonares bilateral de naturaleza indeterminada. Leve dilatación de la aorta ascendente. Ateromatosis aórtica y de arterias coronarias.